Hallazgos:
Árbol traqueo bronquial principal permeable. No se observan focos de condensación. En el segmento anterior del lóbulo superior derecho, se observa un nódulo subpleural de 3 mm (imagen 116) En el segmento basal lateral del lóbulo inferior derecho, se observa otro pequeño nódulo de 2 mm (imagen 247). Superficie pleural sin alteraciones. Corazón de tamaño normal. No se observa derrame pericárdico. Grandes vasos mediastínicos de calibre y trayecto normal. No se observan linfonodos mediastínicos aumentados de tamaño. Linfonodo cervicales bajos en triángulo posterior izquierdo de 9 mm. (Imagen 8). Esqueleto torácico sin lesiones traumáticas ni infiltrativas evidentes.

Impresión:
Nódulos pulmonares derechos, de naturaleza indeterminada. Linfonodo cervical bajo posterior a izquierda, aumentado de tamaño.